TC de tórax
Descripción de hallazgos: Árbol traqueo-bronquial principal permeable. Engrosamiento parietal bronquial difuso, de predominio en lóbulo inferior izquierdo. Algunas impactaciones mucosas en la vía aérea distal, especialmente a izquierda. Pulmones sin imágenes de condensación. Moderado a severo enfisema pulmonar bilateral de predominio apical. En ambos ápices se aprecian algunas opacidades pleuroparenquimatosas parcialmente retráctiles, además de una gran bula en el ápice derecho, de aproximadamente 8 cm. No se observa neumotórax. En la periferia del lóbulo superior izquierdo y peribroncovascular en los segmentos basales posterior y lateral del lóbulo inferior izquierdo y en el segmento basal medial del lóbulo inferior derecho se observa algunas opacidades mal definidas en vidrio esmerilado y micronódulos mal definidos centrolobulillares, así también en el segmento posterior del lóbulo superior derecho. Nódulo pulmonar sólido de 4 mm en el segmento medial del lóbulo medio (imagen 181. Pericardio sin alteraciones. Corazón de tamaño normal. Aumento de calibre de la aorta ascendente hasta 42 mm. Calcificaciones parietales en el arco aórtico y aorta descendente. Tronco de la arteria pulmonar de calibre normal. Linfonodos mediastínicos e hiliares derechos calcificados. Esqueleto torácico sin lesiones. Hernia hiatal por deslizamiento, con fondo gástrico ascendido el tórax. Nódulos tiroideos bilaterales, destacando un nódulo posterior izquierdo, heterogénea de 22 mm. Pequeña imagen hipodensa de 9 mm en el segmento hepático V, de aspecto quístico.
Impresión: Moderado enfisema pulmonar buloso. Vidrio esmerilado y micronódulos centrolobulillares bilaterales, compatibles con compromiso pulmonar inflamatorio - infeccioso. Dilatación de aorta ascendente. Ateromatosis aórtica. Hernia hiatal. Pequeño nódulo pulmonar del lóbulo medio de naturaleza indeterminada. Nódulos tiroideos.